TC de tórax
Hallazgos: Tráquea y bronquios fuentes permeables. El bronquio lobar inferior derecho se encuentra permeable. Ascenso del hemidiafragma derecho. Atelectasia del lóbulo inferior derecho, con respeto del segmento superior. Persiste disminución de volumen del lóbulo superior izquierdo, con algunas bronquiectasias y áreas periféricas de relleno alveolar en el segmento posterior, asociadas a nódulos centrolobulillares con distribución en "árbol en brote" en dicho lóbulo, que además afectan los segmentos superior y basal posterior del lóbulo inferior izquierdo, anterior y posterior del lóbulo superior derecho y, en menor medida, lateral del lóbulo medio. El compromiso centrolobulillar del lóbulo superior derecho ha disminuido discretamente respecto a mayo. Derrame pleural laminar derecho. No se observa neumotórax. Grandes vasos mediastínicos permeables y de calibre normal. Corazón de tamaño conservado. Linfonodos mediastínicos de tamaño normal. Linfonodos hiliares derechos aumentados de tamaño hasta 13 mm. Esqueleto torácico sin lesiones traumáticas ni infiltrativas.
Impresión: Atelectasia lobar inferior derecha. Bronquiolitis infecciosa bilateral de predominio en lóbulos superiores. Considerar TBC. Adenopatías hiliares. Derrame pleural laminar derecho.